INFORME DE TC DE TÓRAX
DESCRIPCIÓN DE HALLAZGOS: La lesión nodular del lóbulo inferior derecho no presenta cambios significativos de tamaño, mide 3.9 x 1.9 cm. Adyacente a la cisura menor se observan dos nódulos pulmonares que han aumentado levemente de tamaño, el mayor de ellos mide 5 mm. y medía 4 mm. Se ha hecho evidente un nódulo de 3 mm. en el segmento superior del lóbulo inferior izquierdo que no se observaba en estudios previos. Hay un nódulo en el lóbulo superior derecho que actualmente no se observa. Grandes vasos de trayecto y calibre conservado. Corazón de tamaño normal. Leve derrame pericárdico. Linfonodos hiliares y mediastínicos normales. Persisten las lesiones óseas blásticas sin cambios significativos.
IMPRESIÓN: Control de enfermedad neoplásica diseminada. Leve aumento de tamaño de dos nódulos pulmonares derechos y aparición un pequeño nódulo en el lado izquierdo . Lesiones óseas sin cambios.